HALLAZGOS:
Ascenso gástrico posterior con esófago gastro anastomosis a nivel del tercio superior del tórax. El estómago ascendido se encuentra distendido de paredes sin engrosamientos evidentes. Árbol tráqueo-bronquial principal permeable. Imagen de 3mm en la pared postero lateral de la tráquea, que persiste parcialmente post tos. Grandes vasos mediastínicos de calibre normal. Arteria subclavia izquierda de trayecto retroesofágico. Pulmones bien insuflados, sin imágenes de condensación ni nódulos. No se observa derrame pleural. Adenopatía mediastínica paraórtica de 10mm Corazón de tamaño normal. Nódulo hipodenso en el lóbulo tiroideo izquierdo de 9mm

IMPRESIÓN:
Ca esófago operado con esófago-gastro anastomosis. Pequeña imagen en la pared póstero-lateral de la tráquea, laque persiste parcialmente post tos. Se sugiere controlar. Adenopatía mediastínica. Nódulo tiroídea izquierdo.